Informe de TC de tórax
Hallazgos: Vía aérea principal permeable. No se observan imágenes de condensación. Nódulo de 2 mm en el segmento basal lateral del LII No se observa derrame pleural ni neumotórax. Finas bandas atelectásicas en el lóbulo medio. Grandes vasos mediastínicos de calibre conservado, con algunas placas de ateroma parcialmente calcificadas parietales aórticas. Corazón de tamaño normal. Linfonodos mediastínicos de tamaño normal. Pequeña hernia hiatal por deslizamiento.
Impresión: Pequeño nódulo pulmonar izquierdo de naturaleza indeterminada. Ateromatosis cálcica aórtica. Pequeña hernia hiatal.